TC de tórax

Hallazgos:
Árbol traqueo-bronquial principal permeable. No se identifica imágenes de condensación ni nódulos pulmonares de carácter sospechoso.. En el presente estudio persisten los múltiples micronódulos de distribución perilinfática, de predominio en los lóbulos superiores, de mayor cuantía a izquierda, algunos de ellos calcificados, con algunos nódulos subpleurales formando pseudoplacas, ya presente en estudio previo, sin variaciones significativas.. Bandas atelectásicas bibasales. Leve enfisema paraseptal y trazas de enfisema centrolobulillar. No se aprecia derrame pleural ni pericárdico. Corazón de tamaño normal. Grandes vasos mediastínicos de calibre y trayecto conservados. Ateromatosis calcificada del arco aórtico, del origen de los troncos supraaórticos y de las arterias coronarias. Adenopatía hiliar derecha de 12 mm, de mayor tamaño (previo 10 mm). Esqueleto torácico sin lesiones óseas traumáticas ni destructivas evidente. Espondilosis dorsal multisegmentaria.

Impresión diagnóstica:
Micronódulos perilinfáticos en los lóbulos superiores, sugerentes de neumoconiosis (silicosis). Adenopatía hiliar derecha, inespecífica. Ateromatosis aortocoronaria. Mínimo enfisema pulmonar.